Tomografía computada de tórax
Hallazgos: Artefacto de movimiento respiratorio en las bases Tráquea y bronquios principales permeables, de calibre normal. Extensos focos de vidrio esmerilado y áreas de condensación panlobares y de ubicación preferentemente periférica, los focos de mayor tamaño se encuentran en el LSD y LII. Ascenso del hemidiafragma derecho. No se observa nódulos, derrame pleural ni neumotórax. Linfonodos paratraqueales inferiores bilaterales, subcarinal e hiliares derechos, de hasta 10 mm. Linfonodos hiliares derechos calcificados. Corazón de tamaño normal. No se observa derrame pericárdico. Calcificación del anillo mitral. Tronco de la arteria pulmonar dilatado, mide 34 mm. Restantes grandes vasos mediastínicos de calibre normal. Ateromatosis calcificada de aorta, vasos supraaórticos y coronarios. Esqueleto torácico sin lesiones infiltrativas ni traumáticas evidentes. Espondilosis multisegmentaria.
Impresión: Hallazgos descritos son altamente sugerentes de neumonía por covid 19. Dilatación del tronco de la arteria pulmonar. Ateromatosis aortocoronaria.